Tomografía computada de tórax

Hallazgos:
Persisten los defectos lineales, no oclusivos, que se extienden desde la vena yugular interna izquierda hasta la vena cava superior. La vena yugular interna derecha aparece disminuida de calibre, y con un defecto parcialmente oclusivo adosado. Ambas venas subclavias permeables. Se han retirado catéter de hemodiálisis. Colaterales venosas de la pared torácica superior derecha y dorsales. Arteria pulmonar permeable en su región central. Aorta torácica con cambios ateromatosos de la pared también presentes en arterias coronarias. Corazón de tamaño normal. Tráquea y bronquios principales permeables, pulmones poco insuflados, con artefacto de movimiento respiratorio, en éstas condiciones ya no se reconoce la opacidades nodulares descritas en estudio previo. Banda parenquimatosa de aspecto atelectásica en lóbulo superior izquierdo, pequeños focos de condensación periféricos en segmentos basales de lóbulo inferior izquierdo , no se demostró lesiones pulmonares cavitadas. Derrame pleural izquierdo laminar.

Impresión:
Pequeños focos de relleno alveolar en lóbulo inferior izquierdo. Ateromatosis aortocoronaria. Persisten signos de trombosis parcialmente oclusiva, crónica que compromete tronco venoso izquierdo, yugular derecha y se insinúa a la vena cava superior. Desarrollo de circulación colateral venosa a través de la pared torácica.